TOMOGRAFÍA COMPUTADA DE TÓRAX
HALLAZGOS: Árbol traqueo bronquial principal permeable. En el parénquima pulmonar hay múltiples focos de relleno alveolar, la mayoría de forma nodular, y marginados por un halo de aumento de densidad en vidrio esmerilado y opacidad reticular, el foco de mayor tamaño corresponde a los segmentos anterior del lóbulo superior izquierdo y lingular superior, no se observa compromiso del lóbulo inferior derecho y en el lóbulo inferior izquierdo solo se encuentra focos a nivel de su segmento superior. Al comparar con radiografías previas disponibles se observa que la lesión del LSI-lingula ha disminuido de tamaño y los focos nodulares de ambos lóbulos superiores han aparecido. No observo cavitación en las lesiones recién descritas, algunas presentan broncograma aéreo. Derrame pleural de leve cuantía bilateral. Pequeña hernia con contenido adiposo póstero lateral izquierda. En el mediastino hay múltiples adenopatías paratraqueales superiores e inferiores y subcarinales y en cadena mamaria interna izquierda. Corazón de tamaño normal. Derrame pericárdico leve. Calcificación en las arterias coronarias y la aorta. Arteria pulmonar de calibre normal. Vía venosa central subclavia derecha con extremo distal en cava superior.
IMPRESIÓN: Extenso compromiso pulmonar con patrón de relleno alveolar multifocal, algunos focos nodulares y con halo plantean infección por hongos.